TOMOGRAFÍA COMPUTADA DE TÓRAX
DESCRIPCIÓN DE HALLAZGOS: Aorta torácica de calibre y trayecto conservados en todos sus segmentos. En particular, no se identifican disminuciones de calibre a nivel del istmo ni de la aorta descendente en su tercio proximal, que sugieran coartación. Medidas de la aorta: Segmento Medida (mm) Anillo valvular aórtico 22 x 26 Porción sinusal 33 x 29 Unión sino-tubular 28 x 29 Aorta ascendente proximal 32 x 31 Aorta ascendente distal 27 x 27 Arco aórtico transverso 26 x 23 Arco aórtico distal 25 x 22 Istmo 28 x 27 Aorta descendente 27 x 24 Aorta infradiafragmática 24 x 22 Aorta a la altura del tronco celíaco 25 Aorta a la altura de la arteria mesentérica superior 22 Aorta a la altura de las arterias renales 16 Aorta infrarrenal 17 Se identifican placas de ateroma mixtas aórticas y en relación al origen del tronco braquiocefálico y de la arteria subclavia izquierda que no determinan ateromatosis significativa. No se observa flap de disección ni hematoma intramural. Tronco de la arteria pulmonar de 28 mm de diámetro. Corazón de tamaño normal. Adelgazamiento y focos de reemplazo adiposo en el miocardio en la región apical del ventrículo izquierdo. Stent en el tercio medio de la arteria descendente anterior y arteria circunfleja. Linfonodos mediastínicos de tamaño normal. Superficies pleurales y pericardio sin alteraciones. Árbol traqueo-bronquial principal permeable. Pulmones sin imágenes de condensación ni nódulos. Esqueleto torácico sin lesiones. Aumento difuso de tamaño de la glándula tiroides.
IMPRESIÓN: Secuelas isquémicas en región apical del ventrículo izquierdo. Ateromatosis aórtica y del origen de los troncos supraaórticos, sin estenosis significativa. Bocio difuso.